Informe de TC de tórax
Hallazgos: Se obtiene adecuada opacificación de la arteria pulmonar y sus ramas. No se observan defectos de llene en el árbol arterial pulmonar compatibles con trombos. Tronco de la arteria pulmonar de 29 mm de diámetro. Cámaras cardiacas de tamaño conservado, con relación VD/VI < 1. Calcificaciones en vasos coronarios. Severo derrame pericárdico, con espesor de hasta 30 mm. Grandes vasos mediastínicos de calibre conservado. Origen común del tronco braquiocefálico y la arteria carótida común izquierda como variante anatómica. Placas calcificadas en arco aórtico y aorta descendente. No se observa derrame pleural significativo. Árbol traqueo-bronquial principal permeable. Pulmones sin focos de condensación ni nódulos sospechosos mayores de 5mm. Nódulo de 5 mm con patrón de calcificación benigna en el lóbulo superior derecho. Extenso engrosamiento septal liso de predominio periférico subpleural y en relación a las cisuras, asociado a opacidades en vidrio esmerilado, configurando en algunas áreas periféricas y basales del parénquima, una imagen tipo “empedrado”. Posible leve retículo en la periferia y bronquiolectasias. Algunos bronquios levemente dilatados en lóbulo superior izquierdo, língula y lóbulo inferior derecho. Pequeño quiste aéreo de 8mm adyacente a la cisura mayor en el lóbulo inferior derecho. Linfonodos mediastínicos menores de 10mm. Esqueleto torácico sin lesiones de aspecto agresivo. Cambios degenerativos de la columna dorsal.
Impresión: Examen sin evidencias de tromboembolismo pulmonar. Extenso engrosamiento septal y densidades en vidrio esmerilado asociadas, que impresionan de probable origen congestivo. Severo derrame pericárdico. Retículo e incipientes elementos de fibrosis, pudieran estar contexto de una enfermedad pulmonar intersticial, por lo que sugiere re-evaluar una vez resuelto el cuadro actual. Ateromatosis coronaria y aórtica.